Hallazgos: Árbol tráqueo-bronquial principal permeable. Bandas atelectásicas subsegmentarias en el lóbulo inferior izquierdo, la língula y el lóbulo medio. Se observan un pequeño nódulo en el lóbulo superior derecho (imagen 54) de 2 mm y dos pequeños nódulos en el lóbulo medio (imágenes 90 y 98) de hasta 3 mm, todos sin cambios. Corazón de tamaño normal. Grandes vasos mediastínicos de tamaño normal con una vena cava superior izquierda persistente que drena en el seno coronario, no se observa la vena innominada. Ateromatosis de la aorta torácica y de los troncos supraaórticos. En la aorta descendente proximal se observa un trombo de 5 mm de diámetro, que no estaba presente en estudio previo. Linfonodo paratraqueal inferior derecho de aproximadamente 12 mm, sin cambios. Fractura por insuficiencia de cuerpo vertebral D5, con adecuado alineamiento del muro posterior, sin componente de partes blandas asociado, sin cambios. Espondilosis dorsal multisegmentaria.
Impresión diagnóstica: Adenopatía paratraqueal inferior derecha sin cambios. Pequeños nódulos pulmonares derechos sin cambios. Ateromatosis aórtica y de troncos supraaórticos. Trombo en la aorta descendente proximal